INFORME DE TC DE TÓRAX
DESCRIPCIÓN DE HALLAZGOS: Árbol tráqueo-bronquial principal permeable. No se observan imágenes de condensación. Nódulos sólidos de hasta 5 mm en el segmento basal lateral y basal posterior del LID (imagen 123). Otros pequeños nódulos pulmonares bilaterales, menores de 5 mm. Superficies pleurales y pericardio sin alteraciones. Corazón de tamaño normal. Dilatación y defectos de llene en ramas arteriales pulmonares lobar inferior derecha y en ramas segmentarias anterior de LSD, del LM, LID y basales anteromedial y lateral del LII y subsegmentarias basales posteriores del LII compatibles con trombos, en este estudio no angiográfico. El tronco arterial pulmonar es de calibre normal. Linfonodos paracardíacos derechos de hasta 7 mm de diámetro menor. Linfonodos paraesofágicos derechos y adyacentes a la vena cava inferior de hasta 12 mm. No se observa lesiones óseas destructivas en el esqueleto torácico. Pequeña hernia hiatal. Nódulo hipodenso de lóbulo tiroideo izquierdo.
IMPRESIÓN: Nódulos pulmonares bilaterales de naturaleza indeterminada. Tromboembolismo pulmonar bilateral de aspecto agudo, sin signos de sobrecarga ventricular derecha. Adenopatías mediastínicas.